TOMOGRAFÍA COMPUTADA DE TÓRAX

HALLAZGOS:
Se compara con TAC previo del 08.01.2010 El árbol tráqueo bronquial principal se observa permeable. Pequeños nódulos pulmonares en el lobulo inferior derecho sin cambios. Han disminuido las densidades centrolobulillares y áreas de atenuación periférica en vidrio esmerilado en ambos pulmones. Pequeño nódulo calcificado en el segmento apico posterior del l lóbulo superior izquierdo. Grandes vasos mediastínicos de trayecto y calibre normal. Pequeñas placas calcificadas en el origen de la arteria subclavia izquierda. Corazón de tamaño normal. No se observa derrame pleural.

IMPRESIÓN:
Pequeños nódulos pulmonares estables en tamaño. Disminución de las opacidades centrolobulillares y áreas de vidrio esmerilado que sugerían enfermedad pulmonar asociada a tabaco.